HALLAZGOS: Aorta torácica de calibre normal. No hay hipertrofia de las arterias bronquiales, las cuales se originan en forma normo tópica de la aorta descendente proximal. Arteria pulmonar de calibre conservado. No hay malformaciones arterio venosa intrapulmonares. Parénquima pulmonar expandidos, sin áreas de consolidación ni opacidades en vidrio esmerilado. No hay derrame pleural ni pericárdico. Corazón de tamaño normal.
IMPRESIÓN: Sin hallazgos de significado patológico. No se demostró malformación vascular del territorio pulmonar.